Informe de TC de tórax

Hallazgos:
Vía aérea central permeable. Tubo traqueal bien posicionado. Pulmones de arquitectura conservada, presentando extensa atelectasia pasiva basal bilateral con bronquios permeables. No observo foco de condensación. Derrame pleural bilateral laminar, sin evidencia de encapsulamiento. No hay adenopatías hiliares, ni mediastínicas. Cardiomegalia global. Catéter de hemodiálisis yugular derecho con extremo en aurícula derecha, pequeño trombo no oclusivo adosado a su trayecto cervical. Vía venosa yugular izquierda con extremo en vena cava superior. Sonda enteral por esófago torácico con extremo distal a nivel gástrico.

Impresión diagnóstica:
Atelectasia de predominio basal bilateral. leve derrame pleural. Trombosis parcial no oclusiva de la vena yugular derecha adosada a catéter.